Descripción de hallazgos:
Árbol traqueo-bronquial principal permeable. Parénquima pulmonar sin imágenes de condensación. Pequeños nódulos pulmonares de 2 mm en el segmento posterior del LSD y en el segmento superior del LII (imágenes 67 y de 71, respectivamente). Corazón de tamaño normal. No se observa derrame pericárdico. Grandes vasos mediastínicos de trayecto y calibre normales No se observan linfonodos mediastínicos aumentados de tamaño. No se observa derrame pleural. Esqueleto torácico sin lesiones óseas destructivas.

Impresión diagnóstica:
Examen sin hallazgos significativos.